INFORME DE TC DE TÓRAX

HALLAZGOS:
Árbol traqueo bronquial permeable. Con respecto a examen previo de septiembre de 2009 se observa que la condensación periférica del segmento anterior del lóbulo superior izquierdo se ve representada por una lesión lineal retráctil, asociada a una bronquiectasia tubular. No se observan focos de condensación. Bulas supbleurales apicales bilaterales. Corazón de adecuado tamaño. Aorta de trayecto y calibre habitual. No se observa neumotórax ni derrame pleural.

IMPRESIÓN:
Lesión residual del lóbulo superior izquierdo.